Hallazgos: Árbol traqueo-bronquial principal permeable. Pulmones adecuadamente insuflados, sin imágenes de condensación ni nódulos sospechosos. Imagen quística aérea de 13 mm en segmento posterior del lóbulo superior derecho, sin cambios. No se identifica derrame pleural ni neumotórax. Corazón de tamaño normal, sin derrame pericárdico. Grandes vasos mediastínicos de trayecto y calibre normales. No se observan linfonodos mediastínicos ni axilares aumentados de tamaño. Nódulo tiroideo derecho de 19 mm. Esqueleto torácico sin lesiones infiltrativas ni traumáticas. Foco de enostosis en cuerpo vertebral dorsal sin cambios.
Impresión: Examen sin evidencias de diseminación torácica.